Tomografía computada de tórax

Hallazgos:
Aorta torácica y segmentos visibles de aorta abdominal, permeables de calibre conservados. Tronco braquiocefalico y sus ramas, arterias subclavia izquierda y arteria carótida común, se originan en forma habitual de arco áortico, permeables, de calibre conservado. Arteria pulmonar y ramas principales permeables, de calibre normal, sin defectos de llene evidentes. Corazón de forma y tamaño normal. no se observa derrame pericardico. Traquea y bronquios principales permeables. No se observa focos de condensaron ni derrame pleural, asi como tampoco neumotórax. Nódulo pulmonar de 3 mm en segmento apicoposterior del lóbulo superior izquierdo. Nódulo de 5 mm en segmento lingular inferior.

Impresión:
AngioTC de tórax sin hallazgos de significado patológico, en especial no hay evidencias de disección. Dos pequeños nódulos pulmonares izquierdos, de natulareza indenterminada.